TC de tórax
Hallazgos: Tráquea y bronquios principales permeables, con secreciones traqueales que se movilizan con la tos. Engrosamiento peribronquial difuso. Moderado enfisema centrolobulillar y paraseptal en ambos lóbulos superioes. Moderado derrame pleural bilateral, mayor a derecha. Densidad en vidrio esmerilado en segmentos basales posteriores derechos, inespecíficas. Bandas atelectásicas bibasales. Tronco de la arteria pulmonar de calibre aumentado, mide 32 mm. Corazón de tamaño aumentado, con dilatación de la aurícula derecha. Dilatación aneurismática de la aorta torácica parcialmente trombosada, de hasta 9 cm, con una endoprótesis que se extiende desde la aorta ascendente hasta la aorta abdominal. En su tercio distal, en el sitio de mayor dilatación, presenta área de mayor densidad en el interior del trombo ya visible en estudio anterior, que no se ha modificado y que puede corresponder a contenido cálcico, pero sin poder descartar un sangrado reciente. No se observan adenopatías mediastínicas.
Impresión: Dilatación aneurismática de la aorta torácica, con endoprótesis y contenido denso en su porción trombosada, sin cambios respecto a estudio anterior, sin poder descartar sangrado reciente. Signos de hipertensión pulmonar. Derrame pleural bilateral, de mayor cuantía a derecha. Enfisema pulmonar. Bandas atelectásicas bibasales. Densidades en vidrio esmerilado en segmentos basales posteriores derechos, inespecíficas.